Informe de TC de tórax
Descripción de hallazgos: Leve menor expansión de campo pulmonar derecho, en presencia de leve hidroneumotórax, asociado a pequeñas atelectasias subsegmentarias en los segmentos dependientes. En el segmento apical del lóbulo superior derecho, en situación subpleural, se identifican pequeñas bulas subpleurales, menores de 10 mm, que en conjunto miden 16 mm. Pequeños nódulos calcificados, no mayores de 3 mm, visibles en la periferia del segmento apical del lóbulo inferior derecho y segmento apical del lóbulo inferior izquierdo. El resto del parénquima pulmonar no demuestra otras alteraciones, en particular áreas quísticas, focos de condensación ni masas intraparenquimatosas. Tráquea y broquios fuentes de trayecto y calibre conservado. No se identifican adenopatías mediastínicas, hiliares ni axilares. Corazón y grandes vasos de aspecto tomográfico normales. No hay desplazamiento de estructuras mediastinicas.
Impresión: Leve hidroneumotórax derecho. Imágenes compatibles con pequeños bulas sublpleurales en el vértice pulmonar derecho.